Informe de TC de tórax
Hallazgos: Árbol traqueo-bronquial principal permeable. Calcificaciones y engrosamiento de las paredes bronquiales, de predominio hacia los segmentos basales con algunos tapones mucosos subsegmentarios. Atelectasia subsegmentaria del segmento anterior del lóbulo superior derecho. No se observa imágenes de condensación. Dos nódulos pulmonares sólidos en el segmento apical del lóbulo superior derecho (36) de 6 mm y otro (45), de 7 mm Nódulo pulmonar sólido en el segmento superior del lóbulo inferior derecho, (95), mide 12 mm. Derrame pleural bilateral, mayor a derecha, asociado a atelectasias pasivas de los segmentos basales de ambos lóbulos inferiores. Corazón de tamaño normal. Leve derrame pericárdico. Grandes vasos mediastínicos de calibre conservados, aorta elongada. Extensa ateromatosis del cayado aórtico. No se observan linfonodos mediastínicos aumentados de tamaño. Esqueleto torácico sin evidencia lesión traumática. Espondilosis dorsal multisegmentaria, con aumento de la cifosis dorsal. Hepatomegalia.
Impresión diagnóstica: Nódulos pulmonares derechos, de aspecto inespecíficos. Leve a moderado derrame pleural bilateral, mayor a derecha, asociado atelectasias pasivas hacia los segmentos basales. Leve derrame pericárdico. Ateromatosis cálcica aórtica. Hepatomegalia.